TC de tórax
Hallazgos: No se observa focos de condensación ni nódulos pulmonares de carácter sospechoso. Superficies pleurales y pericárdica sin alteraciones. Corazón de tamaño normal. Grandes vasos mediastínicos de calibre normal. Arteria subclavia derecha aberrante, como variante anatómica. No se observa linfonodos mediastínicos aumentados de tamaño. Fractura del cuarto arco costal izquierdo posterior, con un desplazamiento de 2 mm. Mínimo aumento de volumen y densidad de las partes blandas adyacentes. No se identifica otras lesiones óseas traumáticas ni destructivas. Hígado algo aumentado de tamaño, con disminución difusa de la densidad. Calcificación puntiforme en el seno renal derecho.
Impresión diagnóstica: Fractura del cuarto arco costal izquierdo, no desplazada. Esteatosis hepática difusa. Microlitiasis renal derecha.